TC de tórax

Hallazgos:
Arbol tráqueo bronquial principal permeable. Estructuras vasculares mediastínicas sin alteraciones. No se observa linfonodos mediastínicos aumentados de tamaño. Cámaras cardíacas de tamaño dentro de rangos normales. Pequeños focos de atenuación en vidrio esmerilado en el segmento posterior del lóbulo superior derecho. No se observa derrame pleural.

Impresión:
Las opacidades del lóbulo superior descritas pueden corresponder a un cuadro infeccioso.